HALLAZGOS: Se logra adecuado contraste a nivel de arteria pulmonar y ramas segmentarias. No se observan defectos de llenado sugerentes de trombos. Grandes vasos mediastínicos de trayecto y calibre normal. Calcificaciones parietales de la aorta. Arteria pulmonar a nivel de la bifurcación de calibre normal., mide 28 mm. Cámaras cardiacas de tamaño normal, sin desviación de septo y con relación VD/VI menor a 1. Árbol tráqueo-bronquial principal permeable. Pulmones bien insuflados, con condensación se segmentos basales posterior y lateral izquierdos y basal lateral derecho :Nódulos de 4 mm en segmento lingular inferio de naturtaleza indeterminada. No se observa derrame pleural. Linfonodos mediastínicos aumentados de número menores a 8mm.
IMPRESIÓN: Examen negativo para tromboembolismo pulmonar. Condensación de ambos lóbulos inferiores.